TC de tórax
Hallazgos: Árbol traqueo-bronquial principal permeable. Bronquiectasias cilíndricas en el bronquio para el lóbulo medio y sus divisiones segmentarias. Pulmones adecuadamente insuflados. No se observan focos de condensación, ni nódulos de aspecto sospechoso mayores a 4 mm. Superficies pleurales y pericardio sin alteraciones. Corazón de tamaño normal. Grandes vasos mediastínicos de calibre normal. Ateromatosis aórtica y coronaria. No se observan linfonodos mediastínicos aumentados de tamaño. Nódulos tiroideos de hasta 16 mm. Esqueleto torácico sin lesiones de aspecto destructivo.
Impresión: Bronquiectasias cilíndricas del bronquio para lóbulo medio. Ateromatosis aórtica y coronaria.